INFORME DE TC DE TÓRAX

HALLAZGOS:
Se logra adecuado contraste a nivel de arteria pulmonar y sus ramas segmentarias. No se identifican defectos de llene endoluminales compatibles con trombos. Arteria pulmonar de calibre aumentado, mide hasta 32 mm de diámetro máximo. La relación ventrículo derecho - ventrículo izquierdo es menor a 1 y no se observa desviación del tabique interventricular hacia la izquierda. Aorta torácica, troncos arteriales supra aorticos y arteria pulmonar de calibre normales y permeables. Corazón de tamaño normal. Leve derrame pericardico. La traquea se encuentra desplazada hacia la derecha en su tercio proximal, presenta calibre aumentado, mide hasta 36 mm. Oclusión del bronquio fuente derecho por contenido denso, con múltiples burbujas en su interior, el que se extiende hacia bronquios lobares. Atelectasia de los segmentos apical y posterior del lóbulo superior derecho. Opacidades parenquimatosas en segmentos anterior del LSD y basales del LID. El parenquima pulmonar a derecha aparece con marcada disminución de la densidad vascular e hipodenso, patron tambien visible en areas parchadas a izquierda. Opacidad periferica pulmonar izquierda, de 31 x 15 mm, localizada en el segmento basal posterior, de bordes parcialmente definidos, sin calcificaciones. Leve derrame pleural izquierdo. No se observa linfonodos mediastínicos mayores a 10 mm. adenopatias traqueobronquiales calcificadas. Ateromatosis calcica de aorta torácica y abdominal. Dilatación de arteria bronquial derecha hasta 5 mm., que nace de cara derecha de la aorta descendente.

IMPRESIÓN:
Examen sin evidencias de tromboembolismo pulmonar. Patrón de bronquiolitis obliterativa del pulmon derecho y en parches a izquierda; retracción pulmonar y bronquial derecha, acentuada distorsion de lumenes bronquiales posiblemente secundarios a TBC. Oclusión de bronquio fuente derecho, traqueomegalia. Foco periférico de relleno alveolar a izquierda, leve derrame pleural. Ateromatosis calcica de aorta.